TC de tórax
Hallazgos: Vía aérea principal permeable. Nódulos pulmonares descritos en examen anterior no presentan variaciones significativas. No se observa aparición de nuevos nódulos. Atelectasias subsegmentarias en segmento anterior del lóbulo superior derecho y en la base izquierda. Ascenso moderado de hemidiafragma derecho con atelectasia pasiva parcial del lóbulo medio y de los segmentos basales del lóbulo inferior derecho. Superficies pleurales y pericardio sin alteraciones. Corazón de tamaño normal. Grandes vasos mediastínicos de trayecto normal. En el contraste administrado por vía periférica extremo superior derecha cavidades de venas colaterales de la pared torácica derecha, y sistema ácigos, hasta la vena cava superior que se ve permeable. No hay flujo a través de la vena subclavia derecha, en este estudio no angiográficos tampoco se presenta la los del tronco venoso izquierdo el que presenta un stent. No se observan linfonodos mediastínicos aumentados de tamaño. Tiroides de aspecto normal. Esqueleto torácico sin evidencia de lesiones traumáticas e infiltrativas. Espondilosis dorsal.
Impresión: Nódulos pulmonares sin cambios. Parálisis diafragmática derecha. Stent en vena braquiocefálica izquierda. Oclusión del eje subclavia - Tronco venoso derecho, con flujo colateral a través de la vena ácigos.